TOMOGRAFÍA COMPUTADA DE TÓRAX

DESCRIPCIÓN DE HALLAZGOS:
Árbol traqueo-bronquial principal permeable. Tenues opacidades en vidrio esmerilado y patrón en mosaico pulmonar bibasal, inespecífico, posiblemente hipoventilatorio. Pequeño nódulo de ubicación subpleural en el segmento anterior del lóbulo superior izquierdo, mide 3 mm (imagen 107). Nódulo subpleural en el segmento basal lateral del lóbulo inferior derecho, mide 10 mm (imagen 175). Otra opacidad pulmonar subpleural de 6 mm en el segmento basal anteromedial del lóbulo inferior izquierdo (imagen 177). No se observa derrame pleural. Superficie pericardica sin alteraciones. No se observa derrame pericárdico. Corazón de tamaño conservado. Grandes vasos mediastínicos de trayecto conservados. La aorta ascendente alcanza hasta 39 mm de diámetro. No se observa linfonodos mediastínicos aumentados de tamaño. Espondilosis dorsal multisegmentaria, con acuñamiento de los cuerpos dorsales medios. Esófago distendido con contenido alimentario. Leve aumento de tamaño difuso de la glándula tiroides.

IMPRESIÓN:
Nódulos pulmonares bilaterales de naturaleza indeterminada. Acuñamiento anterior de los cuerpos vertebrales dorsales medios. Bocio.